Hallazgos: Examen técnicamente adecuado, con buena opacificación de la arteria pulmonar y sus ramas. No se observan defectos de llene en el árbol arterial pulmonar compatibles con trombos. Tronco de la arteria pulmonar de 27 mm de diámetro. Relación VD/VI <1. Dilatación de las aurículas, especialmente de la aurícula derecha. Calcificación del anillo mitral. Leve derrame pericárdico. Calcificaciones aortocoronarias extensas, aorta permeable. No se observan linfonodos mediastínicos aumentados de tamaño. Derrame pleural bilateral moderado, mayor a derecha, con densidad de agua, sin signos de loculación, que determina atelectasia de todo el lóbulo inferior izquierdo. Árbol traqueo bronquial principal permeable, excepto en bronquio lobar inferior izquierdo que se encuentra ocupado por secreciones. Pulmones hipoinsuflados. Múltiples y extensos focos de condensación de predominio peribroncovascular que afecta a ambos pulmones. No se observan nódulos pulmonares sospechosos. Esqueleto torácico sin lesiones de aspecto agresivo, secuela de fractura del segmento distal del cuerpo esternal. Signos de edema del tejido adiposo subcutáneo de la pared toracoabdominal.
Impresión: Examen sin evidencias de tromboembolismo pulmonar. Extensa neumonía multifocal bilateral. Dilatación biauricular. Atelectasia del lóbulo inferior izquierdo, con signos de obstrucción bronquial por secreciones. Derrame pleural bilateral moderado, mayor a derecha y leve derrame pericárdico. Extensas calcificaciones aortocoronarias.